Tomografía computada de tórax

Hallazgos:
Tráquea y bronquios principales permeables. Grandes vasos mediastínicos de trayecto y calibre normal. Defectos de llene compatibles con trombos en ramas segmentarias de ambos lóbulos inferiores y superiores. Pulmones bien insuflados, sin imágenes de condensación. Nódulo sólido de 4 mm en el segmento posterior del lóbulo superior derecho (imagen 66). Nódulo sólido de 2 mm en el segmento lingular (imagen 80). Nódulo sólido de 5 mm en el segmento apicoposterior del LSI (imagen 45). Nódulo sólido de 3 mm en el segmento apicoposterior del LSI (imagen 68). No se observa derrame pleural. No se observa linfonodos mediastínicos aumentados de tamaño. Corazón de tamaño normal. Relación VD/VI menor a 1 Discreto aumento de tamaño del lóbulo tiroideo izquierdo

Impresión:
Tromboembolía pulmonar sin signos de sobrecarga del VD. Nódulos pulmonares sólidos de naturaleza indeterminada.